INFORME DE TC DE TÓRAX
DESCRIPCIÓN DE HALLAZGOS: Vía aérea principal. Pequeño traqueocele derecho. No se observa focos de condensación. Nódulo sólido de 4 mm en el segmento apicoposterior del lóbulo superior izquierdo, inespecífico. Derrame pleural moderado bilateral sin signos de complicación. Engrosamientos pleurales apicales bilaterales, inespecíficos. Corazón de tamaño normal. Pericardio sin alteraciones. Grandes vasos mediastínicos de calibre y trayecto conservado. No se observa linfonodos mediastínicos aumentados de tamaño. Esqueleto torácico sin lesiones infiltrativas ni traumáticas. Cambios degenerativos de la columna dorsal, con leve acuñamiento posterior del cuerpo vertebral de D10. Catéter venoso central con extremo distal en aurícula derecha. Signos de edema del tejido adiposo subcutáneo toracoabdominal. Imagen densa perihepática, que impresiona corresponder a un cálculo biliar parcialmente calcificado.
IMPRESIÓN: Derrame pleural bilateral moderado.